INFORME DE TC DE TÓRAX
Hallazgos. Tráquea y bronquios permeables, de calibre normal. Parénquima pulmonar sin focos de condensación ni nódulos sospechosos. Superficies pleurales normales, sin derrame. Grandes vasos del mediastino de trayecto y calibre normal. Corazón de tamaño normal. No se observan linfonodos hiliares o mediastínicos aumentados de tamaño. Cambios degenerativos de columna dorsal.
IMPRESIÓN: El examen sin hallazgos significativos.